Informe de TC de tórax

Descripción de hallazgos:
Árbol traqueo bronquial principal permeable. No se observa imágenes de condensación. Nódulo sólido de 4 mm en el segmento basal posterior del lóbulo inferior izquierdo (imagen 233), sin cambios respecto a examen previo. Pequeños nódulos centrolobulillares en el segmento posterior del lóbulo superior derecho, también sin cambios. Superficies pleurales y pericardio sin alteraciones. Corazón de tamaño normal. Grandes vasos mediastínicos de trayecto y calibre conservado. Linfonodos mediastínicos de tamaño normal. Adenopatía hiliar derecha de 10 mm, sin cambios. Esqueleto torácico sin lesiones traumáticas ni infiltrativas evidentes. Reservorio de quimioterapia en pared torácica superior izquierda. Catéter con extremo distal en vena cava superior.

Impresión diagnóstica:
Nódulo en lóbulo inferior izquierdo, sin cambios respecto a estudios previos. Resto del estudio sin variaciones desde 2015.